TC DE TÓRAX
HALLAZGOS: Tráquea y bronquios permeables. Nódulo pulmonar en el segmento lateral del lóbulo inferior derecho sin cambios al comparar con estudio anterior. No se observan otros nódulos. No se observa derrame pleural. Corazón de tamaño normal. Linfonodos hiliares y mediastínicos sin alteración. Catéter de quimioterapia con extremo en vena cava superior.
IMPRESIÓN: Nódulo pulmonar derecho inespecífico, sin cambios al comparar con estudio previo.